Tomografía computada de tórax

Hallazgos:
Vía aérea principal permeable. Atelectasias pasivas bibasales posteriores. Derrame pleural bilateral moderado. Corazón levemente aumentado de tamaño. Pericardio sin alteraciones. Grandes vasos hiliares y mediastínicos de trayecto y calibre normal. Placas de ateroma calcificadas en arco aórtico, aorta descendente y vasos supraaórticos. Catéter venoso yugular izquierdo con extremo distal en vena cava superior. No se observan linfonodos mediastínicos aumentados de tamaño. Sonda enteral avanzada a abdomen. Esqueleto torácico sin evidencias de lesiones infiltrativas. Acuñamiento de cuerpo vertebral de T9. Anterolistesis vertebral de L2 y lesiones escleróticas en L1-L2. Hemangiomas de cuerpos vertebrales. Espondilosis dorsal. Luxación anterior de aspecto crónico del húmero derecho. Severos cambios degenerativos en articulación glenohumeral izquierda con deformidad de la cabeza humeral.

Impresión:
Moderado derrame pleural bilateral. Atelectasias pasivas bibasales. Ateromatosis aórtica.